TC de tórax
Descripción de hallazgos: Se obtiene el contraste adecuado en la arteria pulmonar y sus ramas. No se observa defectos de llene sugerentes de trombo. Han desaparecido las imágenes de trombos segmentarios en los lóbulos inferiores visibles en angiotac previo. El tronco de la arteria pulmonar se observa de calibre normal. No se observa signos de sobrecarga ventricular derecha. El árbol traqueobronquial se observa permeable. No se observa focos de condensación ni evidencias de derrame pleural.
Impresión diagnóstica: Examen negativo para tromboembolismo pulmonar.